TOMOGRAFÍA COMPUTADA DE TÓRAX
HALLAZGOS: Vía aérea central permeable. Bronquiectasias cilíndricas en lóbulos inferiores y lóbulo medio. Nódulo de 5 mm en lóbulo inferior izquierdo (imagen 185). Bandas de atelectasia subsegmentaria en el lóbulo medio. Nódulo de 5 mm en lóbulo medio (imagen 119). Corazón y vasos mediastino calibre y trayecto normal, calcificación ateromatosa aórtica y de coronarias. No hay adenopatías hiliares ni mediastínicas. Incidentalmente se observa aumento de tamaño del tiroides que muestra un nódulo del lóbulo derecho. Incidentalmente se observa un nódulo mamario derecho de 1,4 cm. En la región paravertebral izquierda, adyacente al primer cuerpo vertebral dorsal se observa una imagen ovalada de baja densidad de aproximadamente 23 mm, con aspecto de dilatación de vaina radicular.
IMPRESIÓN DIAGNÓSTICA: Nódulos pulmonares de naturaleza indeterminada. Bronquiectasias según lo descrito. Bocio nodular , nódulo mamario.